INFORME DE TC DE TÓRAX
DESCRIPCIÓN DE HALLAZGOS: Vía aérea principal permeable. No se observa foco de condensación. Han desaparecido las imágenes nodulares basales izquierdas descritas en exámenes previos. Escaso enfisema paraseptal en lóbulos superiores. No se observa derrame pleural ni neumotórax. Grandes vasos mediastínicos de calibre y trayecto conservados. Calcificaciones en arterias coronarias. Corazón de tamaño normal. Leve cantidad de líquido pericárdico. Linfonodos mediastínicos e hiliares de tamaño normal. Nódulo hipodenso tiroideo izquierdo de 15 mm. Calcificaciones parietales aórticas.
IMPRESIÓN: Control de aspergilosis invasiva con desaparición de las lesiones nodulares previamente descritas. Ateromatosis cálcica aórtica de arterias coronarias.